TC DE TÓRAX
HALLAZGOS: Árbol traqueobronquial principal permeable. En el lóbulo inferior derecho se identifica una gran masa pulmonar de aspecto neoplásico, de aproximadamente 56 x 47 mm de diámetro, con un nódulo satélite adyacente a su aspecto latera el inferior que mide 17 mm y otros pequeños nódulos pulmonares bilaterales, los de mayor tamaño miden hasta 4 mm y se ubican el segmento basal posterior del lóbulo inferior derecho (imagen 200) y en la língula (imagen 125). No se identifican focos de condensación. Leve derrame pleural derecho. Corazón de tamaño normal. Moderado derrame pericárdico. Grandes vasos mediastínicos de calibre y trayecto conservado. No se identifican adenopatías mediastínicas. Esqueleto torácico sin evidencia de lesiones traumáticas ni destructivas. Hallazgos: Masa pulmonar del lóbulo inferior derecho de aspecto neoplásico asociado a nódulos pulmonares bilaterales. Moderado derrame pericárdico. Leve derrame pleural derecho.